TC DE TÓRAX
DESCRIPCIÓN DE HALLAZGOS: Examen técnicamente adecuado, con buena opacificación de la arteria pulmonar y sus ramas. No se observan defectos de llene en el árbol arterial pulmonar compatibles con trombos. Tronco de la arteria pulmonar de 28 mm de diámetro. Cámaras cardiacas de tamaño conservado, con relación VD/VI < 1. Ateromatosis cálcica coronaria. Severo derrame pericárdico. Grandes vasos mediastínicos sin alteraciones. No se observan linfonodos mediastínicos aumentados de tamaño. Leve derrame pleural izquierdo. Árbol traqueo-bronquial principal permeable. Foco de Condensación - Atelectasia asociado a imágenes en vidrio esmerilado en los segmentos basal posterior y basal lateral del lóbulo inferior izquierdo. Atelectasias subsegmentarias bibasales y en el segmento lingular inferior. Leve enfisema pulmonar centroacinar y paraseptal de predominio en lóbulos superiores, mayor a derecha. Esqueleto torácico sin lesiones traumáticas ni destructivas.
IMPRESIÓN: Examen sin evidencias de tromboembolismo pulmonar. Severo derrame pericárdico. Condensación - Atelectasia asociado a imágenes en vidrio esmerilado en el lóbulo inferior izquierdo que puede estar en contexto inflamatorio-infeccioso. Atelectasias subsegmentarias bibasales. Leve derrame pleural izquierdo. Leve enfisema pulmonar. Ateromatosis coronaria.